Informe de TC de tórax
Hallazgos: Árbol traqueo-bronquial principal permeable. Disminución de calibre de los bronquios del lóbulo inferior derecho. Cambios postquirúrgicos de lobectomía del LID, con leve engrosamiento de la pleura basal, que no ha variado significativamente. Persisten los pequeños focos de vidrio esmerilado asociado a opacidades de configuración en árbol en brote en el segmento lateral del lóbulo medio. Ya no se observan los pequeños focos de relleno alveolar del segmento anterior del lóbulo superior derecho, sin embargo en control actual se observan focos de opacidad en vidrio esmerilado y árbol en el segmento posterior del lóbulo superior derecho, posiblemente de origen inflamatorio infeccioso. Nódulo en vidrio esmerilado de 3 mm en el segmento basal posterior del LII (imagen 211), sin cambios. No han aparecido nuevos nódulos pulmonares sospechosos. Corazón de tamaño normal. Ateromatosis de vasos coronarios. Pericardio sin alteraciones. Grandes vasos mediastínicos de trayecto y calibre conservados. Linfonodo prevascular de 10 mm, parcialmente calcificado, sin cambios con respecto al estudio previo. Esqueleto torácico sin lesiones traumáticas ni infiltrativas evidentes.
Impresión: Pequeños focos de relleno alveolar y bronquiolitis en el campo pulmonar derecho. Nódulo subsólido del LII, sin cambios. Cambios postquirúrgicos de lobectomía inferior derecha. Ateromatosis coronaria.